HALLAZGOS: Examen técnicamente adecuado, con buena opacificación de la arteria pulmonar y sus ramas. No se observa defectos de llene en el árbol arterial pulmonar compatibles con trombos. Tronco de la arteria pulmonar de 25 mm de diámetro. Resto de los grandes vasos mediastínicos de trayecto y calibre normal. Cámaras cardiaca de tamaño conservado, con relación VD/VI < 1. No se observa linfonodos mediastínicos mayores de 10 mm. Superficies pleurales y pericardio sin alteraciones. Tráquea y bronquios principales permeables. Pulmones sin imágenes de condensación. Los micronódulos centrolobulillares de las regiones apicales de los lóbulos superiores persisten sin cambios significativos, sin embargo, hacia las regiones medias del pulmón han disminuido. También persisten sin cambios los nódulos sólidos de los lóbulos superiores. Esqueleto torácico sin lesiones traumáticas ni infiltrativas. Catéter venoso central subclavio derecho y catéter de derivación sin cambios de posición.
IMPRESIÓN: Examen sin evidencia de tromboembolismo pulmonar. Leve disminución de compromiso nodular centrolobulillar bilateral. Resto sin cambios significativos.